Hallazgos: Árbol tráqueo-bronquial principal permeable. Persisten sin variaciones significativas el retículo intralobulillar, el engrosamiento septal, las opacidades en vidrio esmerilado y las bronquiolectasias por tracción en ambos campos pulmonares, de predominio periférico, idéntica distribución. No ha aparecido panalización. También se mantiene el patrón en mosaico difuso que predomina en segmentos inferiores. No hay variaciones en número ni tamaño de los nódulos pulmonares pericisurales bilaterales (imágenes 123, 133 y 158) ni en el nódulo sólido en segmento ápico posterior del LSI (Imagen 114). Superficies pleural y pericárdica sin alteraciones. Corazón de tamaño normal. Grandes vasos mediastínicos de calibre y trayecto normales. Adenopatías mediastínicas subcarinales de hasta 10 mm, sin cambios. Se han hecho evidentes en este estudio contrastado, algunas adenopatías hiliares derechas de hasta 10 mm. Esqueleto óseo sin lesiones traumáticas ni infiltrativas evidentes.
Impresión: Control de enfermedad pulmonar difusa con elementos de fibrosis, sin elementos de progresión significativos. Nódulos pulmonares bilaterales inespecíficos sin cambios. Adenopatías mediastínicas subcarinales e hiliares derechas, sin variaciones.